TC de tórax

Hallazgos:
Examen técnicamente adecuado, con buena opacificación de la arteria pulmonar y sus ramas. Se identifican defectos de llene en múltiples arterias segmentarias de todos los lóbulos pulmonares. Tronco de la arteria pulmonar de 25 mm de diámetro. Cámaras cardiacas de tamaño conservado, con relación VD/VI < 1. Grandes vasos mediastínicos sin alteraciones. Ateromatosis aórtica. Adenopatía paratraqueal inferior derecha. Superficies pleurales y pericardio sin alteraciones. Árbol traqueo-bronquial principal permeable. Pulmones hipoinsuflados, con opacidad en vidrio esmerilado de distribución central y periférica de predominio en ambas bases. Esqueleto torácico sin lesiones.

Impresión diagnóstica:
Tromboembolismo pulmonar en de aspecto agudo de ramas segmentarias para todos los segmentos pulmonares, sin signos de sobrecarga ventricular derecha. Opacidades en vidrio esmerilado bilaterales, puede corresponder a hipoventilación, sin poder descartar neumonia COVID-19.